Hallazgos:
Vía aérea principal permeable. No se observa focos de condensación. Imágenes aisladas de enfisema centrolobulillar. Pequeño nódulo pulmonar de 3 mm en el segmento posterior del lobulo superior derecho. Tres nodulos calcificados en el lóbulo inferior izquierdo, benignos. No se observa derrame pleural. Grandes vasos del mediastino de trayecto y calibre conservados. Corazón de tamaño normal. Linfonodos mediastínicos de tamaño normal. Acuñamiento anterior del cuerpo vertebral de L1.

Impresión:
Pequeño nódulo pulmonar derecho de naturaleza indeterminada. Mínimo enfisema pulmonar. Acuñamiento vertebral de L1.